Hallazgos: Traquea y bronquios principales permeables y de calibre normal. Persisten pequeños nódulos pulmonares menores de 5 mm en el lóbulo medio, segmento anterior del lóbulo inferior derecho y língula, sin cambios respecto a estudio previo. No han aparecido otros nódulos. No se observan focos de condensación. Grandes vasos de configuración y calibre conservado. Corazón de tamaño normal. No se observan linfonodos hiliares o mediastínicos aumentados de tamaño. Glándulas suprarrenales normales. Lesión lítica con bordes escleróticos, de aspecto no agresivo en escápula derecha, mide 8 mm, de similares características a estudio anterior.
Impresión: Control de Ca testicular operado. Nódulos pulmonares bilaterales de carácter indeterminado, sin cambios al comparar con estudio previo. Lesión lítica de aspecto no agresivo en escápula derecha de similares características a estudios anteriores.